Informe de TC de tórax

Hallazgos:
Arteria pulmonar al igual que ramas principales y segmentarias, de calibre normal, permeables sin signos de trombosis. Corazon de tamaño conservado sin derrame pericardico. No hay adenopatias. Campos pulmonares sin imágenes de condensación , con tractos atelectasicos parahiliares derechos en relación al lóbulo superior derecho. No hay derrame pleural ni neumotorax.

Impresión:
Examen negativo para TEP